Informe de TC de tórax
Descripción de hallazgos: Lobectomía inferior derecha. Tráquea y bronquios principales permeables. Se observan múltiples nódulos pulmonares en el campo derecho, varios han aumentado de tamaño, a modo de ejemplo: Nódulo en segmento apical del LSD (img 82) mide 5 mm (anterior 4 mm). Nódulo en segmento anterior del LSD (img 111) mide 5 mm (anterior 4 mm). Nódulo en segmento anterior del LSD (img 154) mide 6 mm (anterior 5 mm). No se observan nuevos nódulos pulmonares. Patrón de mosaico de perfusión bilateral, con atrapamiento aéreo en fase espirativa. Bandas atelectásicas en LSD. Vasos mediastínicos de calibre conservado. No se observa linfonodos mediastínicos, hiliares ni parietales aumentados de tamaño. Cámaras cardiacas de tamaño normal. No se observa derrame pleural ni pericárdico. Estructura ósea sin hallazgos significativos.
Impresión: Nódulos pulmonares que han aumentado de tamaño respecto a estudio previo. Signos de patología de vía aérea pequeña de patrón obliterativo.